TC de tórax
Descripción de hallazgos: Árbol tráqueo-bronquial principal permeable. Grandes vasos mediastínicos de trayecto y calibre normal. Pulmones bien insuflados, sin imágenes de condensación No se observan nódulos mayores de 3 mm. Bandas atelectásicas subsegmentarias basales del LII y segmento basal posterior de LII. No se observa derrame pleural. No se observa linfonodos mediastínicos aumentados de tamaño. Corazón de tamaño normal. Esqueleto óseo sin lesiones traumáticas.
Impresión diagnóstica: Bandas atelectásicas bibasales.